TC de tórax
Hallazgos: Vía aérea principal permeable. No se observa focos de condensación. Nódulo sólido 4 mm en el segmento basal lateral del lóbulo inferior izquierdo (imagen 191). Pequeño nódulo de 2 mm en el segmento anterior de lóbulo superior izquierdo (imagen 84). No se observa derrame pleural. Grandes vasos mediastínicos de calibre conservado, permeables. Corazón levemente aumentado de tamaño. No se observa derrame pericárdico. No se identifica adenopatías hiliares ni mediastínicas. Aumento de tamaño difuso de la glándula tiroides. Esqueleto torácico sin lesiones destructivas.
Impresión: Pequeños nódulos pulmonares izquierdos de naturaleza indeterminada. Cardiomegalia leve.